Tomografía computada de tórax
Hallazgos: Vía aérea central permeable. Engrosamiento parietal bronquial. No se identifican focos de condensación. Atelectasia asociado a cambios postquirúrgicos del lóbulo superior derecho y lóbulo medio. En el segmento anteromedial del lóbulo inferior izquierdo, se identifican imágenes quísticas subpleurales agrupadas, asociado a algunas bronquiectasias que se comunican, tenues calcificaciones periféricas y retracción del parénquima pulmonar adyacente. Adyacente a estas lesiones quísticas segmento existe una opacidad nodular peribronquial que mide 10 mm. Grandes vasos mediastínicos de calibre y trayecto conservados. Escasas placas calcificadas en arco aórtico. Reservorio de quimioterapia en la región pectoral derecha, con catéter yugular, con extremo distal en atrio derecho. Corazón de tamaño normal. No se identifica derrame pericárdico. No se observa adenopatías mediastínicas. Esqueleto sin lesiones traumáticas ni infiltrativas. Pequeña hernia hiatal por delizamiento. Esteatosis hepática. Imagen quística renal derecha de 29 mm.
Impresión diagnóstica: Lesiones quísticas agrupadas en lóbulo inferior izquierdo. Opacidad nodular basal izquierda, de naturaleza indeterminada. Se sugiere controlar. Cambios postquirúrgicos en el lóbulo superior derecho. Ateromatosis calcificada aórtica. Hernia hiatal.